Hallazgos: Examen técnicamente adecuado, con buena opacificación del tronco arterial pulmonar y sus ramas. No se observa defectos de llene en el árbol arterial pulmonar. El tronco de la arteria pulmonar mide 28 mm. Cámaras cardiacas de tamaño conservado, con relación VD/VI < 1. Escasas calcificaciones parietales aórticas. No se observa linfonodos mediastínicos ni hiliares mayores de 10 mm. Superficie pleural y pericárdica sin alteraciones. Tráquea y bronquios principales permeables. No se observa focos de condensación ni nódulos pulmonares mayores de 5 mm. Espondilosis dorsal. No se observa lesiones óseas destructivas.
Impresión: Sin evidencia de tromboembolismo pulmonar.